Hallazgos:
Se observan defectos de llene compatibles con trombos en todos los lóbulos y segmentos pulmonares con trombos también centrales en ambas ramas principales. El calibre de la arteria pulmonar mide 45 mm. Aumento de tamaño de la aurícula y el ventrículo derecho con desviación del tabique interventricular a izquierda y reflujo a la vena cava inferior. La relacion VD-VI es de 2 Aumento de calibre de la vena cava superior e inferior. Árbol tráqueo-bronquial principal permeable. Disminución difusa de la perfusión pulmonar. La aorta ascendente mide 41 mm y la descendente 31 mm Nódulo de 10 mm basal adyacente a la superficie diafragmática. No se observan focos de condensación ni derrame pleural. Linfonodos mediastinicos normales. Quiste pericardico de 42 x 16 mm

Impresión:
Tromboembolismo pulmonar masivo. Signos de hipertension pulmonar y severa sobrecarga ventricular derecha Nódulo pulmonar derecho. Quiste pericardico.